TC de tórax
Hallazgos: Tráquea y bronquios principales permeables, de calibre conservado. Parénquima pulmonar de estructura conservada, sin focos de condensación. Pequeños nódulos pulmonares sin variaciones al comparar con estudio anterior. Pequeño granuloma calcificado en el lóbulo superior izquierdo, sin cambios respecto a estudio previo. Engrosamiento lineal en el aspecto lateral de la cisura menor derecha y superficie pleural, ya presente en estudio previo que impresiona de aspecto residual. Resto de superficies pleurales y pericardio sin alteraciones. Grandes vasos en mediastino de calibre y trayecto conservado. Corazón de tamaño normal. No se identifica linfonodos mediastínicos aumentados de tamaño. No se observan lesiones óseas destructivas o infiltrativas.
Impresión diagnóstica: Pequeños nódulos pulmonares sin variaciones.